Tomografía computada de tórax
Descripción de hallazgos: Árbol traqueo-bronquial principal permeable. Opacidades en vidrio esmerilado difuso en ambos campos pulmonares, imágenes de relleno alveolar peribroncovasculares en LSD. No hay nódulos pulmonares mayor de 4 mm. En espiración, se evidencia áreas de atrapamiento en mosaico que puede ser secundario a enfermedad de la via aérea. Bandas parenquimatosas atelectasicas bibasales, predominantemente del LII que determinan disminucion de volumen del pulmón ipsilateral. No se observa Derrame pleural. Pericardio sin alteraciones Corazón aumentado de tamaño, a expensas de su ventrículo izquierdo a la disminución de la densidad de la sangre a nivel de VI, compatible con anemia. Tronco de la arteria pulmonar de tamaño en el límite normal alto, midiendo 30 mm de diametro. Linfonodos visibles en situación subcarinal y supra aórtica, de hasta 10 mm de diámetro. No se observan linfonodos hiliares ni mediastínicos de más de 10 mm. Esqueleto torácico sin lesiones traumáticas ni infiltrativas evidentes.
Impresión: Foco de relleno alveolar del lóbulo superior derecho, asociado a patrón en vidrio esmerilado, como primera posibilidad plantea patología infecciosa. Cardiomegalia.